Informe de TC de tórax
Hallazgos: El tronco de la arteria pulmonar es de calibre normal (25 mm) las ramas principales e intra pulmonares son permeables, no se demostró evidencia de tromboembolismo. Corazón de tamaño normal, sin dilatación del VD. La tráquea y los bronquios principales son permeables, pulmones poco insuflados con atelectasia subsegmentaria en lóbulo medio, língula y ambos lóbulos inferiores. No hay imágenes de infarto pulmonar. No hay derrame pleural ni pericárdico. Aorta torácica de calibre normal, con leve ateroma parietal. Moderada calcificación de arterias coronarias. En imagen de abdomen superior se observa clips quirúrgicos, y una burbuja de gas de 14 mm en relación al segmento VIII.
Impresión diagnóstica: Examen negativo para tromboembolismo pulmonar. Finas atelectasias pulmonares basales. Ateromatosis aórtica y coronaria. Burbuja de gas en relación al lecho quirúrgico.